Hallazgos: Traqueostomía bien situada, con extremo distal a 35 mm de la carina. Dos tubos de drenaje izquierdos en situación retroesofagica, sin cambios. Condensaciones - atelectásicas bi basales, mayor a izquierda, sin variación significativa. A derecha se observa leve derrame con componente encapsulado. A izquierda pequeño derrame pleural loculado, sin cambios. Colección hidroaérea periesofágica izquierda inferior, sin variaciones significativas. Fractura del 9º arco costal posterior izquierdo, con signos de consolidación. Sonda naso enteral con extremo infradiafragmático. Vía venosa central con su extremo distal en aurícula derecha. Resto del examen sin cambios significativos
Impresión: Derrame pleural derecho parcialmente encapsulado, sin variación significativa. Colección hidroaerea periesofagica izquierda, estable en tamaño en comparación a examen previo Resto sin cambios significativos.